Hallazgos: Tubo traqueal con extremo en bronquio derecho. Bronquio izquierdo ocupado parcialmente por material espumoso. Pulmones poco insuflados, condensación atelectásica de lóbulos inferiores. Gruesas bandas de atelectasia en el lóbulo medio y la língula. Foco mal delimitado en vidrio esmerilado en segmento anterior del lóbulo superior derecho. Derrame pleural bilateral de leve cuantía. Aorta y arteria pulmonar de calibre normal. Corazón de tamaño conservado. Catéter de hemodiálisis subclavio izquierdo con extremo distal en vena cava inferior. Vía venosa central subclavia derecha con extremo en aurícula derecha. Sonda enteral por esófago torácico con extremo a nivel gástrico. No observo neumotórax ni neumomediastino.
Impresión: Intubación monobronquial derecha. Ocupación del bronquio izquierdo por material espumoso. Leve derrame pleural bilateral, condensación con atelectasia de lóbulos inferiores y bandas de atelectasia de lóbulo medio y língula.